Tomografía computada de tórax

Hallazgos:
Tráquea y bronquios principales permeables. Foco de condensación sugerente de infarto del lóbulo inferior derecho

Impresión:
No han aparecido nuevos focos de condensación. Tampoco se ha agregado neumotórax. Persiste defecto de llenado en bifurcación de las ramas arteriales para segmentos basales posterior y lateral del LID, de similares características. Dudoso defecto de llenado de rama segmentaria basal posterior izquierda. Se ha retirado el catéter venoso central derecho con defecto de llene lineal en la periferia de la vena yugular interna derecha. Moderado derrame pleural bilateral, mayor a derecha, de similar cuantía. Corazón de tamaño normal. Discreto derrame pericárdico. Drenaje pleural con extremo distal en receso costofrénico posterior derecho sin cambios de posición. Se ha instalado una sonda enteral con extremo distal en fondo gástrico. Resto del estudio sin cambios significativos.